TC de tórax

Descripción de hallazgos:
Examen técnicamente adecuado, con buena opacificación de la arteria pulmonar y sus ramas. No se observan defectos de llene el árbol arterial pulmonar compatible con trombos. Aorta torácica y troncos supraaórticos de calibre conservado, sin engrosamientos parietales. El tronco arteria pulmonar mide 24 mm de diámetro. Cámaras cardíacas de tamaño conservado, con relación VD/VI menor a 1. No se observa linfonodos mediastínicos aumentado de tamaño. Árbol traqueo-bronquial principal permeable. No se identifica imágenes de condensación ni nódulos sospechosos. No se observan lesiones óseas infiltrativas ni destructivas. Hernia hiatal por desplazamiento, con ascenso del fondo gástrico hacia el tórax.

Impresión diagnóstica:
Estudio vascular sin hallazgos de significado patológico. Hernia hiatal por deslizamiento.